Hallazgos:
Árbol traqueo bronquial principal permeable. Algunas bronquiectasias basales bilaterales. No se observa foco de condensación. Nódulos pulmonares sólidos bilaterales (imágenes 55,57, 65, 86, 89, 96, 109, 137, 157), el mayor de ellos de 4 mm ubicado en el segmento basal lateral del LID. Nódulo pulmonar calcificado de 2 mm el segmento superior del lóbulo inferior izquierdo, benigno. Escasas opacidades reticulares subpleurales en el segmento lateral del LM, inespecíficas. Superficies pleurales y pericardio sin alteraciones. Corazón de tamaño normal. Grandes vasos mediastínicos de trayecto y calibre normales. Ateromatosis aórtica. No se observa linfonodos mediastínicos aumentados de tamaño. Esqueleto óseo sin lesiones de aspecto traumático o infiltrativo. Pequeña hernia hiatal por deslizamiento. Nódulos hipodensos tiroideos bilaterales.

Impresión:
Nódulos pulmonares bilaterales, de naturaleza indeterminada. Ateromatosis aórtica. Nódulos tiroideos. Pequeña hernia hiatal.